Tomografía computada de tórax
Hallazgos: Aorta torácica de trayecto y calibre normales. No se identifica flap de disección, hematoma intramural ni úlceras penetrantes en la aorta intratorácica ni en el segmento abdominal visualizado. Placas parietales ateromatosas en la aorta descendente, sin estenosis significativa. Placas parietales calcificadas en el cayado y en el origen de la arteria subclavia izquierda. Tronco arterial pulmonar de calibre normal. No se observa trombos en sus ramas principales. Árbol traqueo-bronquial principal permeable. No se observa imágenes de condensación ni nódulos sospechosos. Aumento de la densidad pulmonar subpleural en el aspecto posterior de los lóbulos inferiores, compatible con hipoventilación. Leve enfisema paraseptal y centrolobulillar en los lóbulos superiores. Tenues densidades micronodulares mal definidas en los lóbulos superiores, posiblemente en relación con hábito tabáquico. Pequeño nódulo de 4 mm en el segmento anterior de lóbulo superior derecho (imagen 82). Superficies pleurales y pericardio sin alteraciones. Corazón de tamaño normal. No se observa linfonodos mediastínicos aumentados de tamaño. Esqueleto torácico sin lesiones traumáticas ni infiltrativas evidentes. Lesiones hepáticas quísticas de aspecto simple.
Impresión: Examen sin evidencias de patología aórtica aguda. Ateromatosis aórtica y de arteria subclavia izquierda. Leve enfisema pulmonar. Pequeño nódulo pulmonar derecho de naturaleza indeterminada. Quistes hepáticos.